Hallazgos:
Se obtuvo buena representación del tronco y las ramas de la arteria pulmonar. Se observan múltiples defectos de llenado en bifurcación de arteria pulmonar derecha, arterias para los segmentos anterior, posterior y apical del lóbulo superior derecho, subsegmentaria en segmento medial del lóbulo medio, en el origen de arteria para el segmento superior del lóbulo inferior, y en arterias para los segmentos anterior, posterior y lateral del lóbulo inferior derecho. A izquierda a nivel de la bifurcación de la arteria pulmonar derecha, y en arterias para los segmentos anterior, ápico-posterior, y língula superior e inferior del lóbulo superior izquierdo, y en arterias para los segmentos superior, anteromedial, lateral posterior del lóbulo inferior izquierdo. Calibre del tronco de la arteria pulmonar de tamaño límite, alcanza hasta 30 mm La relación entre el diámetro del ventrículo derecho y el ventrículo izquierdo es menor a 1. No se observa derrame pericárdico ni derrame pleural. A nivel del parénquima pulmonar no observo focos de condensación. El calibre de las arterias bronquiales se encuentra dentro de lo normal.

Impresión:
TEP multisegmentario bilateral, sin signos de sobrecarga de ventrículo derecho.